Descripción de hallazgos: Examen técnicamente adecuado, con buena opacificación de la arteria pulmonar y sus ramas. No se observan defectos de llene en el árbol arterial pulmonar compatibles con trombos. Tronco de la arteria pulmonar de 25 mm de diámetro. Cámaras cardiacas de tamaño conservado, con relación VD/VI < 1. No se identifica derrame pericárdico. Grandes vasos mediastínicos sin alteraciones. No se observan linfonodos mediastínicos aumentados de tamaño. Leve derrame pleural izquierdo . Árbol traqueo-bronquial principal permeable. Extensas opacidades en vidrio esmerilado en ambos lóbulos superiores principalmente a derecha de distribución peribroncovascular. Existen además opacidades parcheadas en vidrio esmerilado de los restantes lóbulos pulmonares, de menor magnitud que lo descrito en lóbulos superiores. No se observa nódulos mayores de 6 mm. Fractura del tercio medio del cuerpo esternal levemente cabalgada de aspecto antiguo. Secuelas de fracturas de los arcos costales izquierdos del 8vo al 10mo en su aspecto posterolateral. No se identifican otras lesiones traumáticas ni destructivas evidentes en el esqueleto torácico visible. Catéter de venosos en grado el derecho mucosos tramo distal en aurícula derecha.
Impresión: Examen sin evidencias de tromboembolismo pulmonar. Los hallazgos descritos en el parénquima pulmonar pueden estar en el contexto de un cuadro de etiología inflamatoria - infecciosa. Valorar en contexto clínico. Leve derrame pleural izquierdo. Secuelas de fracturas del cuerpo esternal y de los arcos costales izquierdos descritos.